TC DE TÓRAX

HALLAZGOS:
Árbol traqueobronquial principal permeable. No se observa foco de condensación ni nódulos sospechosos. Bronquiectasias en el segmento superior del lóbulo inferior derecho asociado a leve retracción cisural, de aspecto secuelar. Atelectasias subsegmentarias bilaterales. Fibrosis focal periosteofitos en el segmento basal medial del LID. Escasas densidades centrolobulillares sugerentes de impactacion mucosa de via aérea periférica en el LII. No se observa derrame pleural ni derrame pleural. Corazón de tamaño normal. Ateromatosis coronaria y mínima aortica. Grandes vasos mediastínicos de calibre normal. Linfonodos mediastinicos menores de 10 mm, con algunos linfonodos hiliares y mediastinicos parcialmente calcificados. En el esqueleto torácico no se observan lesiones óseas destructivas. Cambios degenerativos dorsales. Nódulos tiroideos bilaterales. Calcificación retroareolar en mama izquierda.

IMPRESIÓN:
Ateromatosis coronaria y aortica. Nódulos tiroideos. Bronquiectasias en el segmento superior del LID Calcificación mamaria izquierda, se sugiere estudiar de forma dirigida.